Tomografía computada de tórax
Descripción de hallazgos: Examen técnicamente adecuado, con buena opacificación de la arteria pulmonar y sus ramas. No se observa defectos de llene en el árbol arterial pulmonar compatibles con trombos. Tronco de la arteria pulmonar de tamaño conservado, mide 27 mm de diámetro. Cámaras cardiacas aumentadas de tamaño, con aumento de las aurículas Ateromatosis coronaria. Calcificaciones en el anillo mitral. Marcapaso con electrodos intracavitarios con sus extremos distales ubicados en aurícula y ventrículo derecho. Ateromatosis de aorta ascendente, arco aórtico y aorta descendente. Resto de grandes vasos mediastínicos de calibre y trayecto conservado. No se observa derrame pleural ni neumotórax. Árbol traqueo bronquial principal permeable. El parénquima pulmonar mantiene los cambios de enfermedad pulmonar intersticial fibrosa con patrón consistente con UIP, sin cambios respecto a examen previo. No se observa focos de condensación ni nódulos sospechosos Linfonodos mediastínicos de tamaño normal. Pequeña hernia hiatal por deslizamiento. No se identifica lesiones óseas destructivas.
Impresión: Examen sin evidencias de tromboembolismo pulmonar. Enfermedad pulmonar intersticial fibrosa compatible con UIP, sin cambios respecto a examen previo. Cardiomegalia. Ateromatosis aortocoronaria. Pequeña hernia hiatal.